Tomografía computada de tórax

Descripción de hallazgos:
Árbol tráqueo-bronquial principal permeable. Dilatación de la arteria aorta ascendente que alcanza un diámetro de hasta 43m mm. Placas ateromatosas calcificadas. SEGMENTO DIAMETRO (mm) Anillo valvular 26 Región sinusal 38 Unión sinotubular 35 Aorta ascendente 43 Cayado 26 Istmo 23 Aorta descendente proximal 29 Aorta descendente distal 24 Arteria pulmonar de trayecto y diámetro conservado. Pulmones bien insuflados, sin imágenes de condensación Bandas atelectásicas subsegmentarias basales izquierdas. No se observa derrame pleural. No se observa linfonodos mediastínicos aumentados de tamaño. Corazón aumentado de tamaño a expensas de las cavidades izquierdas.

Impresión:
Dilatación aneurismática de la aorta ascendente. Ateromatosis aórtica Cardiomegalia.